TC DE TÓRAX
HALLAZGOS: Tubo traqueal bien posicionado. Tráquea y bronquios principales permeables, se observa ocupación del lumen del bronquio lobar inferior derecho por material hipodenso que impresiona corresponder a secreciones. Hay bronquiectasias cilíndricas y varicosas, distribuidas principalmente en lóbulo medio y língula. Múltiples imágenes de impactación mucosa en los bronquios subsegmentarios, difuso. Focos de relleno alveolar de distribución peribronquial en los lóbulos inferiores. En el parénquima pulmonar se advierte marcada heterogeneidad de la densidad del parénquima, con extensas áreas de disminución de la densidad con aspecto de atrapamiento aéreo que comprometen fundamentalmente el pulmón derecho y ambos lóbulos inferiores. No observo masas pulmonares. Hay un derrame pleural de moderada cuantía bilateral. La arteria pulmonar y la aorta son de calibre normal. Vía venosa central por vía supraclavia izquierda con extremo distal a nivel de la vena cava superior. Hay extensas calcificaciones en la aorta y arterias coronarias. Corazón de tamaño normal. Moderada calcificación del pericardio, asociado a engrosamiento, existiendo un mayor compromiso adyacente a la aurícula derecha y región atrio ventricular izquierda. No se observa derrame pericárdico. Linfonodos aumentados de tamaño de ubicación paratraqueal inferior, ventana aorto pulmonar.
IMPRESIÓN: Acentuada alteración difusa de la vía aérea, con un patrón de bronquiolitis hipersecretora, extenso atrapamiento aéreo, bronquiectasias e imágenes de impactación mucosa. Pericarditis crónica, calcificada. Derrame pleural bilateral de moderada cuantía. Ateromatosis calcificada aorto coronaria.